Informe de TC de tórax
Hallazgos: Árbol traqueo-bronquial principal permeable. Pulmones sin imágenes de condensación ni nódulos sospechosos. Superficies pleurales y pericardio sin alteraciones. No se observa derrame pleural. Corazón de tamaño normal. Aumento de calibre del tronco de la arteria pulmonar, mide 32 mm de diámetro. Resto de los grandes vasos mediastínicos de trayecto y calibre normales. Ateromatosis aortocoronaria. No se observan linfonodos mediastínicos aumentados de tamaño. Esqueleto torácico sin lesiones traumáticas ni infiltrativas evidentes. Esteatosis hepática.
Impresión: Aumento de calibre del tronco de la arteria pulmonar, lo que puede traducir hipertensión pulmonar.. Ateromatosis aortocoronaria. Esteatosis hepática.